Informe de TC de tórax
Descripción de hallazgos: Arbol traqueobronquial con presencia de escasas secreciones, permeable. Severo derrame pleural derecho, sin evidencias de engrosamiento o nódulos pleurales, asociado a atelectasia global del lóbulo inferior derecho y parcial del lóbulo superior derecho y medio. Derrame pleural laminar izquierdo. No se identifican imágenes de condensación ni nódulos mayores a 4 mm. Derrame pericárdico anterior de leve cuantía cuyo bolsillo mide 12 mm medidos en el eje axial. Adenopatías en las cadenas mamarias internas, de 5 mm la mayor a derecha. No se observan lesiones óseas destructivas. En los cortes complementarios abdominales se identifica presencia de ascitis de cuantía no evaluable. En el riñón izquierdo en su tercio medio se identifica lesión hipodensa redondeada de 7 mm. Bazo accesorio de 32 mm parcialmente fusionado.
Impresión diagnóstica: Derrame pleural derecho severo, sin signos inflamatorios pleurales, que puede corresponder a un “hidrotórax hepático” Atelectasia pasiva pulmonar derecha asociada al derrame. Derrame pleural laminar izquierdo. Ascitis.